Tomografía computada de tórax
Hallazgos: Examen técnicamente adecuado, con buena opacificación de la arteria pulmonar y sus ramas. Múltiples defectos de llene central en el árbol arterial pulmonar compatibles con trombos, que comprometen a derecha desde el segmento distal de la rama principal de la arteria pulmonar extendiéndose hacia ramas segmentarias y subsegmentarias del lóbulo superior derecho y lóbulo medio, y hacia la rama interlobar para lóbulo inferior derecho extendiéndose hasta algunas ramas segmentarias y subsegmentarias lobares inferiores. A izquierda se identifica también numerosos trombos que comprometen la rama para lóbulo inferior izquierdo y todas sus ramas segmentarias, así como algunas ramas segmentarias y subsegmentarias del lóbulo superior y língula. Tronco de la arteria pulmonar de 27 mm de diámetro. Cámaras cardiacas de tamaño conservado, con relación VD/VI mayor de 1. Grandes vasos mediastínicos de calibre normal. Placas ateromatosas parcialmente calcificadas en aorta y en origen de la arteria subclavia izquierda. No se observan linfonodos mediastínicos aumentados de tamaño. Pequeños linfonodos paracardíaco derecho de 4 mm y otro paraesofágico izquierdo de 6 mm, inespecíficos. Superficies pleurales y pericardio sin alteraciones. Árbol traqueo-bronquial principal permeable. Pulmones sin imágenes de condensación ni nódulos mayores de 5 mm. Granuloma calcificado apical derecho, benigno. Opacidad nodular de morfología poligonal en segmento anterior del lóbulo superior derecho de 5 mm, con aspecto de linfonodo intrapulmonar. Esqueleto torácico sin lesiones destructivas evidentes.
Impresión diagnóstica: Tromboembolismo pulmonar central derecho y segmentario bilateral de aspecto reciente, con alta carga embólica y signos sugerentes de sobrecarga ventricular derecha. Ateromatosis aórtica y de vasos supraaórticos.